INFORME DE TC DE TÓRAX
HALLAZGOS: Vía aérea principal permeable. No se observa imágenes de condensación ni nódulos sospechosos. Pequeñas bandas atelectásicas basales bilaterales y en língula. No se observa derrame pleural. Pericardio sin alteraciones. Corazón de tamaño normal. Grandes vasos mediastínicos permeables, de trayecto y calibre normales, con ateromatosis aórtica no calcificada. No se observa linfonodos mediastínicos ni axilares aumentado de tamaño. Lesión osteolítica del séptimo arco costal anterior derecho, con fractura consolidada. Otras lesiones hipodensas tenues pequeñas en el esqueleto torácico, que no han variado significativamente
IMPRESIÓN: Estudio sin variaciones significativas.